Hallazgos: Tráquea y bronquios principales izquierdos permeables. No se observa focos de condensación ni nódulos sospechosos en el pulmón izquierdo. Signos de pleuroneumonectomía derecha. El espacio post neumonectomía se encuentra ocupado principalmente por líquido, con algunas burbujas de gas. Existe continuidad entre el contenido del espacio post neumonectomía hacia las partes blandas de la pared torácica derecha, formando extensas colecciones líquidas con gas que alcanzan el plano cutáneo, especialmente a través del cuarto espacio intercostal anterior, en su conjunto miden aproximadamente 18,6 cm en su diámetro mayor en el plano axial. No se observa derrame pleural a izquierda. Grandes vasos del mediastino de calibre conservado. Corazón de tamaño conservado. Leve cantidad de líquido pericárdico. Linfonodos mediastínicos de tamaño normal. Esqueleto torácico sin lesiones destructivas. Imágenes focales hepáticas hipodensas bilaterales, posiblemente quistes.
Impresión: Pleuroneumonectomía derecha. Hallazgos compatibles con fístula pleurocutánea derecha.